Informe de TC de tórax
Hallazgos: Vía aérea principal permeable. Traqueostomía, bien posicionada. No se observa focos de condensación. Atelectasias segmentarias bibasales. Grandes vasos mediastínicos permeables y de calibre conservado. Corazón de tamaño normal, no se observa derrame pericárdico. Nódulos hipodensos tiroideos bilaterales. Pequeñas várices periesofágicas. Líquido pleural laminar bilateral. Sonda enteral avanzada a abdomen. Catéteres centrales bilaterales con extremo de la unión cavo atrial. Sin lesiones óseas de carácter agresivo. Mínimo acuñamiento de cuerpos vertebrales lumbares. Fusión de las apófisis espinosas de T2 y T3.